Tomografía computada de tórax
Hallazgos: Ascenso del hemidiafragma derecho, posiblemente por paresia frénica. Masa pulmonar central inferior derecha, ubicada en el lóbulo medio, de bordes lobulados y espiculados, que produce disminución de calibre y engrosamiento de la pared de los bronquios para el lóbulo medio y segmentos basales del lóbulo inferior derecho. Esta lesión contacta la pleura diafragmática y mediastínica y sin evidente invasión en este estudio sin contraste. Adenopatía subcarinal de 36 mm en el eje menor bajo la carina, contactando la pared lateral derecha del esófago. Adenopatía paratraqueal derecha de 22 mm en el eje menor. Engrosamiento nodular en relación a la superficie pleural del lóbulo superior derecho de 12 mm. Nódulo contactando la superficie mediastínica derecha de 15 mm. Nódulo sólido de 5 mm en el segmento anterior del lóbulo superior derecho (imagen 153). En el pulmón izquierdo se identifican dos nódulos, uno en el lóbulo superior izquierdo de 4 mm (imagen 102) y otro adyacente a la cisura mayor de 7 mm (imagen 150). Tenues opacidades micronodulares centrolobulillares en vidrio esmerilado de predominio en lóbulos superiores, con aspecto de bronquiolitis respiratoria en relación con hábito. Leve cantidad de retículo subpleural. Moderado enfisema centrolobulillar y paraseptal. Corazón de tamaño normal. Leve cantidad líquido pericárdico. Grandes vasos mediastínicos de trayecto normales. Placas de ateroma calcificado aórticas y origen de arterias supra aórticas y coronarias. Esqueleto torácico sin lesiones infiltrativas evidentes. Espondilosis multisegmentaria. Incidentalmente se observa nódulo suprarrenal izquierdo, 19 mm.
Impresión: Masa pulmonar central derecha de aspecto neoplásico. Nódulos pulmonares sugerentes de lesiones secundarias. Adenopatías mediastínicas. Nódulo suprarrenal izquierdo. Enfisema pulmonar.